INFORME DE TC DE TÓRAX
HALLAZGOS: Se obtuvo escasa opacificación de arteria pulmonar, esta condiciones no se reconoce signos de tromboembolismo. Corazón de tamaño normal, sin dilatación del VD. Aorta torácica de calibre conservado. Masa mediastínica que ocupa la región subcarinal y receso ácigo esofágico, y respecto a tomografía previa presentan mayor necrosis, con un área quística, y se continúa hacía el plano pleural derecho, determina derrame con realce lineal de la pleura, sin evidencia de encapsulamiento, esto se asocia a colapso atelectásico del lóbulo inferior derecho, bronquios permeables. Vía aérea central permeable. Pulmones poco insuflados con atelectasias subsegmentarias bilaterales, no observo nódulos o masas pulmonares. No se demostró adenopatías mediastínicas. Reservorio subcutáneo de la pared torácica superior derecha con extremo distal del catéter en aurícula derecha. No se demostró o lesión ósea destructiva.
IMPRESIÓN DIAGNÓSTICA: Masa mediastínica en continuidad con nódulos pleurales derechos, y asociado a derrame pleural derecho, que han aumentado con respecto a estudio previo, la masa presenta signos de necrosis parcial. Atelectasia pasiva derecha. Examen con limitaciones técnicas, negativo para tromboembolismo pulmonar.